Descripción de hallazgos:
Se logra adecuado contraste a nivel de arteria pulmonar y ramas segmentarias. No se observan defectos de llene sugerentes de trombos. Arteria pulmonar a nivel de la bifurcación de calibre normal. Corazón de tamaño levemente aumentado, sin desviación de septo y con relación VD/VI menor a 1. Árbol tráqueo-bronquial principal permeable. Grandes vasos mediastínicos de trayecto y calibre normal. Calcificaciones parietales de la aorta. Pulmones bien insuflados, en segmento apicoposterior del LSI se observa una pequeña condensación de base pleural y atelectasias subgmentarias basales bilaterales. Nódulo subpleural ubicado en el segmento lateral del lóbulo medio de 5 mm y otro en el segmento superior de LII de 2 mm. Leve derrame pleural bilateral. No se observa linfonodos mediastínicos aumentados de tamaño. Cateter venoso central insinuado en tronco braquiocefalico. En abdomen visible se observa lave cantidad de líquido libre perihepático, vesícula biliar sobredistendida y gladulas suprarenales levemente aumentadas de grosor.

Impresión:
Examen negativo para tromboembolismo pulmonar. Condensación apical izquierda. Nódulos pulmonares, de naturaleza indeterminada. Atelectasias subsegmentarias basales bilaterales. Derrame pleural bilateral, leve. Cardiomegalia. Ascitis. Hipertrofia suprarenal.